Tomografía computada de tórax
Hallazgos: Tráquea y bronquios de calibre normal, permeables. Nódulo pulmonar de 3 mm en el segmento basal posterior del lóbulo inferior derecho imagen (imagen 169). Pequeña opacidad peribronquiolar de 2 mm en segmento anterior del lóbulo superior derecho (imagen 116). Linfonodos subcisurales bilaterales. No hay evidencias de condensación. No se identifica derrame pleural. Corazón de tamaño normal. Arteria pulmonar y aorta de calibre conservado. No se identifica adenopatías en mediastino. Timo sin lesiones. Leve hipertrofia glándula mamaria bilateral. No se identifica lesiones óseas.
Impresión: Pequeño nódulo pulmonar derecho, de carácter indeterminado.